Hallazgos: Examen técnicamente adecuado, con buena opacificación de la arteria pulmonar y sus ramas. No se observan defectos de llene en el árbol arterial pulmonar compatibles con trombos. Tronco de la arteria pulmonar de 25 mm de diámetro. Cámaras cardiacas de tamaño conservado, con relación VD/VI menor a 1. No se observa derrame pericárdico. Grandes vasos mediastínicos de calibre conservado. No se observan linfonodos mediastínicos ni axilares aumentados de tamaño. No se observa derrame pleural. Árbol traqueo-bronquial principal permeable. Múltiples opacidades en vidrio esmerilado bilaterales, alguna de ellas nodulares, periféricas, con mayor compromiso del lóbulo inferior derecho asociado a algunos focos de condensación. En el esqueleto torácico no se observan lesiones óseas destructivas.
Impresión: Examen sin evidencia de tromboembolismo pulmonar. Neumonía multifocal, hallazgos altamente sospechosos de neumonía por COVID 19.